Informe de TC de tórax

Hallazgos:
Examen técnicamente adecuado, con buena opacificación de la arteria pulmonar y sus ramas. Defecto de llenado central y dilatación en la lobar inferior derecha y sus ramas segmentarias. Defectos de llenado centrales en las ramas para los segmentos medial del LM, lingular y segmento anteromedial del lóbulo inferior izquierdo Tronco de la arteria pulmonar de calibre normal, mide 22 mm de diámetro. Cámaras cardiacas con relación VD/VI mayor a 1. No se observa derrame pericárdico. Ateromatosis aórtica. No se observan linfonodos mediastínicos ni hiliares aumentados de tamaño. Leve derrame pleural izquierdo. Árbol traqueo-bronquial principal permeable. No se observan imágenes de condensación ni nódulos sospechosos. Opacidades en vidrio esmerilado subpleurales en la língula. Bandas atelectásicas bibasales. Esqueleto torácico sin lesiones de aspecto agresivo. Discreto acuñamiento de la plataforma superior del cuerpo vertebral de T6.

Impresión:
Tromboembolismo pulmonar agudo lobar y segmentario bilateral en los territorios descritos, con leve dilatación ventricular derecha, que puede reflejar sobrecarga. Foco de vidrio esmerilado lingular, puede corresponder a infarto - hemorragia pulmonar. Derrame pleural izquierdo leve. Ateromatosis aórtica.